TC de tórax
Hallazgos: Aorta torácica de calibre y trayecto conservados en todos sus segmentos. Tronco de la arteria pulmonar de 25 mm de diámetro. Corazón de tamaño normal. Linfonodos mediastínicos de tamaño normal. Superficies pleurales y pericardio sin alteraciones. Árbol traqueo-bronquial principal permeable. Pulmones adecuadamente insuflados, sin imágenes de condensación ni nódulos. Algunas opacidades peribroncovasculares en vidrio esmerilado en el segmento anterior del lóbulo superior derecho, de aspecto inflamatorio. Atelectasia subsegmentaria del segmento medial del lóbulo medio. Esqueleto torácico sin lesiones.
Impresión: Examen sin evidencias de síndrome aórtico agudo. Algunas opacidades en el lóbulo superior derecho sugerente de proceso inflamatorio/infeccioso inicial.